TC de tórax
Hallazgos: Se logra adecuado contraste a nivel de aorta. No se observan defectos de llene sugerentes de trombos, ni alteraciones parietales. Aorta de calibre normal, con algunas calcificaciones parietales.Arteria pulmonar a nivel de la bifurcación mide 29 mm. Calcificaciones coronarias. Troncos supraaórticos permeables, origen conjunto del tronco braquiocefelico y la carótida izquierda. Cámaras cardiacas de tamaño normal, sin desviación de septo y con relación VD/VI menor a 1. Árbol tráqueo-bronquial principal permeable. Grandes vasos mediastínicos de trayecto y calibre normal. Pulmones bien insuflados, sin imágenes de condensación. En el parénquima de ambos pulmones se observan algunas imágenes quísticas, de hasta 18 mm. Pequeño micronódulo de 2 mm en el segmento medial del LMD. No se observa derrame pleural. Algunos linfonodos hiliares derechos y subcarinales calcificados. Lóbulo tiroideo izquierdo, levemente aumentado de volumen, asociado a imagen hipodensa en su interior y calcificaciones, desplazando levemente la traquea hacia contralateral.
Impresión: Leve ateromatosis aortica, sin placas ulceradas. Ateromatosis coronaria. Aumento de volumen tiroídeo izquierdo. Quistes pulmonares.